DESCRIPCIÓN DE HALLAZGOS: Vía aérea principal permeable. Engrosamiento pleuroparenquimatoso apical izquierdo con algunas calcificaciones nodulares en su espesor de aspecto secuelar. En el lóbulo medio hay un área retráctil de relleno alveolar, marginada por opacidades centrolobulillares en árbol en brote, (imagen 212). Atelectasias subsegmentarias basales izquierdas. Múltiples nódulos pulmonares sólidos en lóbulo inferior izquierdo, el mayor tamaño lingular inferior de 6 mm (imagen 199). No se demostró lesiones pulmonares cavitarias. No se observa derrame pleural. Corazón de tamaño normal. Pericardio sin alteraciones. Grandes vasos mediastínicos de trayecto y calibre normales. Linfonodo calcificado paratraqueal inferior derecho. Adenopatía de 12 mm en hilio pulmonar derecho. Pequeño quiste coloideo tiroideo derecho de 5 mm. Esqueleto torácico sin lesiones infiltrativas.
IMPRESIÓN DIAGNÓSTICA: Opacidad de relleno alveolar y bronquiolitis descrita en el lóbulo medio, de aspecto inflamatorio - Infeccioso, no se puede descartar reactivación. Adenopatía hiliar derecha. Cicatriz parenquimatosa del lóbulo superior izquierdo. Nódulos pulmonares de naturaleza indeterminada.